Descripción de hallazgos: Árbol tráqueo-bronquial principal permeable. Grandes vasos mediastínicos de trayecto y calibre normales. Pulmones bien insuflados, sin imágenes de condensación. Pequeño nódulo calcificado de aspecto benigno en la língula. No se observa derrame pleural. No se observan adenopatías mediastínicas, hiliares ni parietales. Corazón de tamaño normal, con discreta compresión del ventrículo derecho por pectus excavatum. No hay derrame pericárdico. En el espesor del músculo serrato anterior izquierdo, se observa una masa bien definida, de densidad adiposa, que mide 49 x 20 mm.
Impresión: Masa intramuscular de la pared torácica, de estirpe lipomatosa. Pectus excavatum.